Tomografía computada de tórax
Descripción de hallazgos: Árbol traqueo bronquial central permeable. Bronquiectasias en el lóbulo superior izquierdo. Engrosamiento bronquial difuso y algunas secreciones en la vía aérea central. Condensación que compromete casi todo el lóbulo superior izquierdo. En la língula se observa una colección líquida en la periferia, con nivel hidroaéreo que mide 38 x 34 x 65 mm. El pulmón izquierdo se encuentra disminuido de volumen y el lóbulo inferior presenta hipodensidad, con menor número de estructuras vasculares. Derrame pleural leve izquierdo. Tenues densidades en vidrio esmerilado peribroncovasculares en el lóbulo superior derecho. Grandes vasos mediastínico de calibre y trayecto normal. Linfonodos mediastínicos supraaórticos y paratraqueles inferiores izquierdos de hasta 12 mm. Pequeñas adenopatías en la cadena mamaria interna izquierda de 5 mm. Corazón de tamaño normal. Leve derrame pericárdico. Espondilosis de columna dorsal. Esqueleto torácico sin lesiones traumáticas ni infiltrativas evidentes.
Impresión: Neumonía necrotizante del lóbulo superior izquierdo. Derrame pleural izquierdo leve. Adenopatías mediastínicas y en cadena mamaria interna a izquierda. Leve derrame pericárdico. Tenue opacidad en vidrio esmerilado de lóbulo superior izquierdo, posiblemente origen inflamatorio.